TC de tórax
Descripción de hallazgos: Árbol tráqueo-bronquial principal permeable. Pulmones sin imágenes de condensación. Persiste el retículo intralobulillar periférico bilateral, asociado a algunas bronquiolectasias por tracción, el que presenta idéntica distribución de predominio basal y subpleural. No ha aparecido panalización. No se observa nódulos pulmonares mayores de 5 mm. Superficies pleurales sin alteraciones. Corazón de tamaño normal. Leve engrosamiento pericárdico, sin cambios ni derrame asociado. Grandes vasos mediastínicos de trayecto y calibre normales. Adenopatías mediastínicas subcarinales de hasta 16 mm, sin variaciones significativas. Esqueleto torácico sin lesiones destructivas ni infiltrativas evidentes. Pequeña hernia hiatal. Engrosamiento parietal nodular asimétrico del esófago torácico distal y calcificaciones adyacentes a la pared anterior esofágica sin cambios.
Impresión: Enfermedad pulmonar intersticial con algunos elementos de fibrosis, sin cambios significativos. Engrosamiento pericárdico leve.